Descripción de hallazgos: Examen técnicamente adecuado, con buena opacificación de la arteria pulmonar y sus ramas. No se observan defectos de llene en el árbol arterial pulmonar compatibles con trombos. Cardiomegalia asociada a un aumento del diámetro del tronco de la arteria pulmonar de 35 mm, sin cambios. Grandes vasos mediastínicos de calibre conservado, placas de ateroma en aorta, ramas principales y arterias coronarias. Cambios por cirugía de revascularización coronaria. No se identifica derrame pleural ni neumotórax. Árbol traqueo bronquial principal permeable, engrosamiento de paredes bronquiales. Áreas de panal de predominio en lóbulos superiores, opacidades reticulares y en vidrio esmerilado de distribución peribroncovascular y periferica, con predominio basal asociado a quistes aislados y áreas atrapamiento aereo. No se identifica foco de condensación. Nódulos pulmonares en el segmento apical del lóbulo superior derecho y basal lateral del lóbulo inferior derecho, sin cambios. No se identifican linfonodos mediastínicos aumentados de tamaño. Disminución de altura de cuerpos vertebrales T12 y lumbares con acuñamiento, compatible con fracturas por aplastamiento. Vertebroplastia en cuerpo vertebral T12. Tiroides aumentada de tamaño, sin cambios. Vesícula con paredes calcificadas.
Impresión diagnóstica: Examen sin evidencias de tromboembolismo pulmonar. Enfermedad pulmonar intersticial difusa fibrosante, con patrón sugerente de neumonía intersticial por hipersensibilidad, estable. Nódulos pulmonares derechos, indeterminados, sin cambios. Cardiomegalia asociado signos de hipertensión pulmonar. Ateromatosis calcificada aórtica y coronaria. Resto del estudio sin variaciones.